Informe de TC de tórax

Descripción de hallazgos:
Vía aérea principal permeable. Extensas opacidades pulmonares en vidrio esmerilado y algunos focos de relleno alveolar, de distribución preferentemente peribroncovascular, con mayor compromiso a derecha. Nódulos pulmonares bilaterales sólidos de distribución al azar, de mayor tamaño y número que en examen previo. Ha aparecido una masa pulmonar sólida de 40 x 24 mm en el segmento medial del lóbulo medio. No se observa derrame pleural. Grandes vasos mediastínicos de calibre conservado. Corazón de tamaño normal. No se observa derrame pericárdico. Linfonodos mediastínicos de tamaño normal. Esqueleto sin lesiones destructivas.

Impresión diagnóstica:
Vidrio esmerilado y focos de relleno alveolar bilaterales, compatibles con infección por germen oportunista. Nódulos pulmonares bilaterales y masa pulmonar derecha de aspecto secundario.